Antecedentes:
Cáncer de próstata.

Descripción de hallazgos:
Tráquea y bronquios principales permeables. Enfisema paraseptal y centrolobulillar leve de distribución heterogénea con mayor compromiso de lóbulos superiores. Leve dilatación de la aorta ascendente que alcanza 40 mm de diámetro. Leve dilatación del tronco de la arteria pulmonar (33 mm). Ateromatosis aórtica. Corazón de tamaño normal. Calcificaciones en arterias coronarias. Pericardio fino. Pequeños tapones mucosos en bronquios subsegmentarios. Focos escleróticos focales en el esqueleto visible, y aplastamiento de vertebras dorsales D2 y D9. sin cambios.

Impresión:
Enfisema pulmonar leve. Leve dilatación de la aorta ascendente. Ateromatosis cálcica aórtica y coronaria. Lesiones escleróticas oseas sin cambios.